Hallazgos: Examen técnicamente adecuado, con buena opacificación de la arteria pulmonar y sus ramas. No se observan defectos de llene en el árbol arterial pulmonar compatibles con trombos. Tronco de la arteria pulmonar de 27 mm de diámetro. Cámaras cardiacas de tamaño conservado, con relación VD/VI < 1. Grandes vasos mediastínicos sin alteraciones. No se observan linfonodos mediastínicos aumentados de tamaño. Corazón de tamaño normal. Pericardio sin alteraciones. Condensación atelectásica completa de lóbulo inferior izquierdo, asociado a broncograma mucoso y, foco de condensación en el segmento basal posterior del lóbulo inferior derecho. Moderado derrame pleural izquierdo, de bordes convexos, de ubicación antigravitatorio y aspecto loculado.
Impresión: Examen sin evidencias de tromboembolismo pulmonar actual. Condensación atelectásica completa de lóbulo inferior izquierdo y foco de condensación en el segmento basal posterior del lóbulo inferior derecho. Moderado derrame pleural izquierdo, de aspecto loculado.